Tomografía computada de tórax
Hallazgos: Arbol tráqueo bronquial principal permeable. Estructuras vasculares mediastínicas sin alteraciones. Nódulo calcificado de 3.5 mm. de diámetro en el segmento posterior del lóbulo superior derecho. Nódulo calcificado de 2 mm. de diámetro en el segmento posterior del lóbulo superior derecho. Se observa algunas placas calcificadas en las paredes de la aorta descendente. Corazón de tamaño normal. No se observa linfonodos mediastínicos aumentados de tamaño. No se observa derrame pleural.
Impresión diagnóstica: Pequeños nódulos pulmonares calcificados de aspecto benigno.